Tomografía computada de tórax
Descripción de hallazgos: Vía aérea central permeable. Pulmones de arquitectura conservada. Cicatriz con material de sutura y engrosamiento de partes blandas del lóbulo inferior a derecha sin cambios. Múltiples nódulos pulmonares compatible con implantes de predominio basal, que no han variado significativamente con respecto a tomografía previa. No observo nuevos nódulos. Corazón y grandes vasos son de calibre y trayecto normal, no hay adenopatías mediastínicas. Superficies pleurales, pericardio sin alteraciones. No se demostró lesiones óseas torácicas.
Impresión diagnóstica: Nódulos pulmonares compatibles con metástasis, que han permanecido estables en tamaño. Cicatriz quirúrgica de lóbulo inferior derecho, sin cambios significativos.